Hallazgos: Árbol traqueo-bronquial principal permeable. No se observa foco de condensación. Múltiples nódulos sólidos bilaterales, asimétricos, de distribución aleatoria, el de mayor tamaño en el segmento anterior de lóbulo superior derecho de 8 mm. No se observa derrame pleural. Corazón de tamaño normal. Superficie pericárdica sin alteraciones. Cambios quirúrgicos de revascularización miocárdica. Grandes vasos mediastínicos de calibre conservado. Múltiples placas de ateromas calcificadas aórticas, vasos supra aórticos y coronarias. Adenopatías paratraqueales inferior derecha y subcarinal de hasta 10 mm. En el esqueleto torácico no se observan lesiones óseas destructivas. Cambios degenerativos dorsales. Alambres de esternotomía bien alineados y continuos.
Impresión: Múltiples nódulos pulmonares sólidos bilaterales de naturaleza indeterminada, considerar implantes secundarios como primera posibilidad. Adenopatías mediastínicas. Ateromatosis aórtica, vasos supraaórticos y coronarias.